Tomografía computada de tórax
Hallazgos: Tráquea y bronquios de calibre normal, permeables. Persiste nódulo de 6 mm lóbulo inferior izquierdo, sin variación. No se han agregado otras lesiones nodulares pulmonares ni áreas de condensación. Discreto retículo en aspecto inferior del lóbulo medio, sin cambios. No se observa derrame pleural. Corazón de tamaño normal. Ateromatosis aortocoronaria sin variación. Arteria pulmonar de calibre conservado. Tronco vasculares supraaórticos de calibres conservados. No se han agregado adenopatías mediastino. Catéter yugular derecho con extremo distal en la vena cava superior. No se observan lesiones óseas destructivas.
Impresión: Nódulo pulmonar aislado en el lóbulo inferior izquierdo, estable. No hay variaciones significativas respecto del control previo.